INFORME DE TC DE TÓRAX

ANTECEDENTES CLÍNICOS:
Shock séptico. Sospecha de foco abdominal.

HALLAZGOS:
Artefacto de movimiento que limita el rendimiento del examen. Tráquea y bronquios principales permeables. Engrosamiento bronquial de los bronquios segmentarios del lóbulo inferior derecho. Pulmones hipoinsuflados. Engrosamiento intersticial liso bilateral de predominio central y apical, asociado a opacidades en vidrio esmerilado perihiliar bilateral. Foco de condensación en el lóbulo inferior derecho, de predominio en los segmentos superior y basal posterior, acompañado de opacidades en vidrio esmerilado circundantes. Superficie pleural y pericárdica sin alteraciones relevantes. Corazón aumentado de tamaño a expensas del ventriculo izquierdo. Grandes vasos mediastínicos de trayecto y calibre normales. Ateromatosis aórtica y de vasos supraaórticos. No se observan linfonodos mediastínicos mayores de 10 mm. Cambios degenerativos de la columna dorsal.

IMPRESIÓN:
Foco de condensación y opacidades en vidrio esmerilado del lóbulo inferior derecho, de aspecto inflamatorio - Infeccioso. Signos de congestión pulmonar. Cardiomegalia. Ateromatosis aórtica.